TOMOGRAFÍA COMPUTADA DE TÓRAX
HALLAZGOS: Árbol traqueo bronquial principal de calibre normal y permeable. Leve derrame pleural bilateral, con atelectasia pasiva en el aspecto posterior de ambos lóbulos inferiores. No se observa imágenes de condensación. Nódulos pulmonares en los siguientes segmentos. - anterior del lóbulo superior derecho: 4 mm. - segmento basal lateral del lóbulo inferior derecho (2): 4 mm. - língula inferior: 4 mm. No se observa neumotórax. Corazón de tamaño normal, con derrame pericárdico laminar. Grandes vasos del mediastino de calibre normal. No se observan linfonodos mediastínicos aumentados de tamaño. Leve neumomediastino asociado a enfisema subcutáneo en la pared torácica anterior.
IMPRESIÓN: Leve neumomediastino. Leve derrame pleural bilateral. Pequeños nódulos pulmonares de naturaleza indeterminada. Derrame pericárdico laminar.